Informe de TC de tórax
Descripción de hallazgos: Examen técnicamente adecuado, con buena opacificación de la arteria pulmonar y sus ramas. No se observan defectos de llene en el árbol arterial pulmonar compatibles con trombos. Rama ascendente de la arteria pulmonar izquierda con marcada disminución de calibre. Tronco de la arteria pulmonar de 23mm de diámetro. Cámaras cardiacas de tamaño conservado, con relación VD/VI < 1. Aorta de calibre normal, con múltiples placas ateromatosas, algunas calcificadas. Destaca un trombo mural en la aorta abdominal, a nivel de la emergencia de las arterias renales, que ocupa más del 50% del lumen del vaso. El resto de los grandes vasos mediastínicos no muestran alteraciones significativas. Adenopatía en hilio pulmonar derecho y subcarinal, ambas de 10mm del eje menor. No se observan otros linfonodos mediastínicos aumentados de tamaño. Árbol traqueo-bronquial principal permeable, con engrosamiento difuso de las paredes bronquiales. A la evaluación en venta pulmonar se observa extenso enfisema bufoso izquierdo que compromete gran parte del lóbulo superior, principalmente los segmentos apical, anterior y posterior. A derecha se aprecia enfisema buloso apical y paraseptal del lóbulo superior. Pequeño foco de condensación en el segmento basal posterior del lóbulo inferior derecho. En el lóbulo medio se identifica un nódulo sólido de 8mm, de bordes espiculados. Derrame pleural laminar bilateral, con signos de loculación a izquierda por el aspecto posteromedial. Pericardio sin alteraciones significativas. Esqueleto torácico sin alteraciones relevantes. Incidentalmente se observan múltiples nódulos tiroideos, el mayor de 14mm a derecha.
Impresión: Examen sin evidencias de tromboembolismo pulmonar. Enfisema buloso bilateral mayor a izquierda y paraseptal derecho. Foco de condensación basal derecho. Derrame pleural bilateral laminar con signos de loculación a izquierda. Trombo mural en aorta abdominal a nivel de emergencia de arterias renales, que determina una estenosis mayor al 50%. Adenopatía en hilio pulmonar derecho y subcarinal. Nódulo sólido de bordes espiculados en el lóbulo medio, que se sugiere controlar.